Informe de TC de tórax
Hallazgos: Aorta torácica permeable y de calibre conservado. Presenta extensas placas de ateroma parcialmente calcificadas parietales. No se observa hematoma intramural, flap de disección ni cambios inflamatorios perivasculares. Troncos supraaórticos permeables, con una placa ateromatosa hipodensa de superficie irregular que determina estenosis mayor de 50% en el segmento proximal de la arteria subclavia izquierda. Orígenes del tronco celíaco, arteria mesentérica superior y arterias renales permeables. Dilatación de la aorta descendente infrarrenal de aproximadamente 28 mm, con un trombo de superficie irregular en sus paredes de imagen luminal hipodensa lineal, que puede corresponder a pequeño flap de disección o a fragmento de trombo. Tronco arterial pulmonar de calibre normal, sin trombos en sus ramas principales. Corazón de tamaño conservado, con aumento del grosor de la pared del VI. Extensa ateromatosis coronaria. Dos stent en CD. No se observa derrame pericárdico. Linfonodos mediastínicos de tamaño normal. Pequeño linfonodos hiliares derechos de hasta 9 mm. No se observa derrame pleural. Vía aérea principal permeable. Engrosamiento difuso de las paredes bronquiales. No se observa focos de condensación ni nódulos sospechosos. Leve enfisema pulmonar paraseptal. Esqueleto torácico sin lesiones de tipo infiltrativo. Leve disminución de altura anterior del cuerpo vertebral L1. Dos quistes renales bilaterales de aspecto simple.
Impresión diagnóstica: Extensa ateromatosis aortocoronaria. Aneurisma de la aorta infrarrenal. Estenosis significativa de arteria subclavia izquierda. Hipertrofia ventricular izquierda. Enfisema pulmonar leve. Quistes renales bilaterales. Leve acuñamiento de L1.